Descripción de hallazgos: Se obtiene contraste adecuado de la arteria pulmonar y sus ramas hasta el nivel segmentario. No se observa defectos de llene sugerentes de trombo. Pulmones bien insuflados. No se observa focos de condensación. No se observa derrame pleural. Cámaras cardíacas de tamaño normal. Relación ventrículo derecho - ventrículo izquierdo menor a 1.
Impresión: Examen negativo para tromboembolismo pulmonar.